Tomografía computada de tórax
Descripción de hallazgos: Aorta torácica presenta los siguientes diámetros: Anillo: 20 mm. Senos: 28 mm. Unión seno tubular: 20 mm. La aorta ascendente tubular tiene un diámetro de 24 mm. Arco aórtico de calibre normal, origen conjunto de arteria innominada y carótida común izquierda. Troncos supraaórticos permeables en sus segmentos proximales. Aorta torácica descendente proximal y media de calibre normal, se dilata bruscamente en el tercio distal, en concordancia con el inicio de un defecto de la íntima, con un flap de disección ya conocido. El diámetro máximo de la aorta comprometida se encuentra en aorta torácica descendente distal, y es de 38 mm. Arteria pulmonar de calibre normal a nivel del tronco, las ramas intrapulmonares presentan defectos netos en las segmentarias basal posterior del lóbulo inferior derecho, y lóbulo inferior izquierdo, no completamente oclusivos. Corazón de tamaño normal sin dilatación del VD. No hay derrames pleural ni pericárdico. Múltiples acuñamientos vertebrales dorsales. Catéter de hemodiálisis yugular derecho con su extremo distal en aurícula derecha, presenta un defecto neto en su trayecto a nivel de la unión cavo atrial y orejuela, compatible con trombo pericatéter, de 22 mm.
Impresión: Tromboembolismo pulmonar. Disección localizada de la aorta descendente, tipo B, asociada a dilatación aneurismática según lo descrito. Trombosis pericatéter en la unión cavo atrial y orejuela derechas.